TC de tórax

Descripción de hallazgos:
Vía aérea principal permeable. Leve engrosamiento y dilatación bronquiolar en el segmento apicoposterior del lóbulo superior izquierdo, con algunas impactaciones mucosas distales. No se observa focos de condensación. Nódulo poligonal subpleural en el segmento basal anteromedial del lóbulo inferior izquierdo de 7 mm, sin cambios, posiblemente linfonodo intrapulmonar. No se observa nódulos de morfología sospechosa. Pequeños nódulos hipodensos tiroideos bilaterales. Superficie pleural lisa, sin derrame. Vasos mediastínicos de calibre normal y permeables. Corazón de tamaño normal, no se observa derrame pericárdico. Linfonodos mediastínicos de tamaño normal. Barras y tornillos de osteosíntesis en columna dorsolumbar. No se observa lesiones óseas de carácter agresivo.